HALLAZGOS:
Árbol traqueo bronquial principal permeable. No se observan focos de condensación. Persiste nódulo paracisural derecho, el cual mide 6 mm, sin cambios significativos respecto a estudio previo (imagen 181). No han aparecido nuevos nódulos en el presente estudio. No se observa derrame pleural. Corazón de tamaño normal. Pericardio sin alteraciones. Grandes vasos mediastínicos de trayecto y calibre conservado. Ateromatosis coronaria izquierda. No se observa linfonodos mayores de 10 mm en el mediastino. No se evidencia lesiones óseas traumáticas ni destructivas en el esqueleto óseo torácico.

IMPRESIÓN DIAGNÓSTICA:
Nódulo pulmonar derecho, sin cambios significativos respecto a estudio disponible de febrero de 2016.